Hallazgos: Se logra adecuado contraste de arteria pulmonar y de sus ramas intrapulmonares. No se identifican defectos de llene de la arteria pulmonar ni de sus ramas. Tronco de arteria pulmonar mide 32 mm. Relación VD/VI menor a 1. Ascenso del hemidiafragma izquierdo. Atelectasia de LII. Opacidades bilateral en vidrio esmerilado, inespecífico. Puede estar en el contexto de un compromiso infeccioso. Corazón aumentado de tamaño. Pericardio sin alteraciones. Calcificaciones parietales aorticas y coronarias. No se observan linfonodos mediastínicos mayores a 10 mm.
Impresión: Examen sin signos de tromboembolismo actual. Opacidades en vidrio esmerilado bilateral que puede corresponder a un compromiso infeccioso. Atelectasia en el LII. Cardiomegalia. Ateromatosis calcica aortica y coronaria.